INFORME DE TC DE TÓRAX
DESCRIPCIÓN DE HALLAZGOS: Árbol tráqueo-bronquial principal permeable. Grandes vasos mediastínicos de trayecto y calibre normal. Como variante anatómica se identifica nacimiento de la arteria carótida izquierda desde tronco arterial braquiocefálico. Calcificaciones aórticas marginales. Pulmones bien insuflados. Opacidades basales posteriores de carácter hipoventilatorio. Nódulo de de 3 mm en segmento medial de lóbulo medio. Calcificaciones lineales y puntiformes en hilio derecho No se observa derrame pleural No se observa linfonodos mediastínicos aumentados de tamaño. Corazón de tamaño normal. Tiroides heterogénea con algunas áreas hipodensas.
IMPRESIÓN: Nódulo pulmonar de naturaleza indeterminada bocio